Tomografía computada de tórax

Descripción de hallazgos:
Cánula de traqueostomía bien posicionada. Engrosamiento bronquial difuso. Algunas secreciones en el bronquio intermedio. Resolución de la opacidad alargada del segmento apicoposterior del lóbulo superior izquierdo, descrita en estudio previo. Ha aparecido una opacidad subpleural en el segmento posterior del lóbulo superior derecho, con leve retracción pleural y presencia de bronquiectasias por tracción, y una opacidad nodular de 10 mm en el segmento anterior del lóbulo superior izquierdo (imagen 102), ambas asociadas a estructuras bronquiales periféricas levemente dilatadas. Estabilidad de las opacidades lineales irregulares pulmonares bilaterales periféricas, mayor en los lóbulos inferiores, con algunas bronquiolectasias por tracción y presencia de micronódulos calcificados, que ha derecha son levemente más numerosas que en estudio previo, sin panalización. Engrosamiento pleuropulmonar anterior en los lóbulos superiores, sin cambios. Trazas de enfisema centrilobulillar. No se observa derrame pleural. Pericardio sin alteraciones. Grandes vasos mediastínicos de trayecto y calibre normal. Placas ateromatosas mixtas predominantemente hipodensas en la aorta y vasos supraaórticos, con algunas calcificaciones coronarias. Corazón de tamaño normal. No se observa linfonodos mediastínicos aumentados de tamaño. No se aprecian lesiones destructivas en el esqueleto torácico. Secuela de fractura no consolidada del arco posterior de la undécima costilla. Pequeña hernia hiatal por deslizamiento.

Impresión diagnóstica:
Aparición de opacidades pulmonares focales en ambos lóbulos superiores, posiblemente de naturaleza inflamatoria/infecciosa. Signos de enfermedad pulmonar difusa, de patrón indeterminado, sin cambios significativos respecto estudio previo. Leve enfisema pulmonar. Ateromatosis aortocoronaria y de los vasos supraaórticos.